Descripción de hallazgos:
La aorta torácica es de calibre normal, alcanza 3 cm en la porción ascendente y 1.9 cm en la porción descendente, no presentando signos de disección. No observo placas ateromatosas en la aorta ascendente ni el arco. Los tronco supraaórticos emergen de manera habitual y son de calibre normal en el segmento visible. Fina placa ateromatosa blanda de superficie lisa, cuyo espesor no supera los 2 mm en el tercio medio de la aorta descendente. Ambas arterias mamarias internas permeables, con un calibre cercano a los 3 mm. Corazón de tamaño normal. No observo alteraciones pericárdicas. Pulmones bien insuflados, no observo áreas de condensación ni nódulos. En el mediastino no hay adenopatías. Esófago torácico de características normales. Se observa una imagen de stent a nivel de la arteria coronaria descendente anterior.

Impresión diagnóstica:
No se demostró evidencias de alteración significativa de la aorta torácica. Fina placa ateromatosa blanda de la aorta descendente.